Tomografía computada de tórax
Hallazgos: Árbol tráquea bronquial principal permeable. No se observa focos de condensación ni nódulos pulmonares. Superficies pleurales y pericardio sin alteraciones. Corazón de tamaño normal. Grandes vasos mediastínicos de trayecto y calibre normales. La lesión sólida para-esofágica izquierda ha aumentado de tamaño respecto a estudio previo, ahora mide aproximadamente 33 x 34 mm en el plano axial (imagen 168, serie 2). No han aparecido otras adenopatías. Tejído tímico en el espacio pre-vascular, sin cambios. Esqueleto sin lesiones destructivas evidentes.
Impresión: Lesión sólida para-esofágica izquierda que ha aumentado de tamaño respecto a estudio previo.